Informe de TC de tórax

Descripción de hallazgos:
Árbol traqueo-bronquial, permeable. Engrosamiento difuso de la pared de la tráquea y bronquios principales. Trazas de enfisema centroacinar. Líneas subpleurales y atelectasias lineales en segmentos posteriores de ambos lóbulos inferiores, de probable origen hipoventilatorio. No se observan focos de condensación. No se identifican nódulos pulmonares de aspecto sospechoso. No se observa derrame pleural. Corazón de tamaño normal. Extensa atoromatosis cálcica coronaria. No se identifica derrame pericárdico. Grandes vasos mediastínicos de trayecto conservado. Dilatación aneurismática de la aorta ascendente de hasta 45 mm. Dilatación de la arteria pulmonar, mide hasta 34 mm. Extensa ateromatosis cálcica en el arco aórtico, aorta descendente y de vasos supraaórticos. En la aorta ascendente no se observan placas de calcio. No se identifican linfonodos mediastínicos aumentados de tamaño. Esqueleto torácico sin lesiones de aspecto agresivo. En imágenes de cortes abdominales se observa ateromatosis cálcica de arterias viscerales. Lesión quística en el polo inferior del riñón izquierdo que mide aproximadamente 27 mm. No se identifica hidronefrosis.

Impresión diagnóstica:
Leve enfisema pulmonar. Extensa ateromatosis aortocoronaria y de vasos supraaórticos. Dilatación aneurismática de la aorta ascendente. Dilatación de la arteria pulmonar, hallazgo que podría estar en contexto de hipertensión pulmonar.